TC de tórax
Hallazgos: Arbol tráqueo bronquial principal permeable. Pulmones adecuadamente insuflados. No se observan signos de condensación, nódulo de 8 mm. en el segmento medial del lóbulo medio, no se observan otros nódulos. Corazón de tamaño normal. No se observa derrame pleural ni pericárdico. Leve engrosamiento pleural en la región superior bilateral, inespecífico. Grandes vasos mediastínicos de trayecto y calibre conservado. No se observan linfonodos mediastínicos o hiliares aumentados de tamaño. No se observan adenopatías supraclaviculares o axilares. No se observan lesiones óseas traumáticas ni destructivas. Espondilosis dorsal.
Impresión: Nódulo pulmonar derecho de naturaleza indeterminada.